Informe de TC de tórax
Hallazgos: Árbol tráqueo-bronquial principal permeable. No se observan imágenes de condensación ni nódulos sospechosos. Superficies pleurales y pericardio sin alteraciones. Corazón de tamaño normal. Aumento de tamaño y prominencia hacia anterior del seno de valsalva derecho sin signos de complicación. Tronco de la arteria pulmonar de calibre conservado. No se observan linfonodos mediastínicos aumentados de tamaño. Esqueleto torácico sin lesiones traumáticas ni destructivas.
Impresión diagnóstica: Examen sin hallazgos sugerentes de enfermedad neoplásica. Leve dilatación aneurismática del seno de valsalva derecho